TOMOGRAFÍA COMPUTADA DE TÓRAX
HALLAZGOS: Árbol tráqueo-bronquial principal permeable, con secreciones traqueales y bronquiales. Pequeño traqueocele de 4 mm. Grandes vasos mediastínicos de trayecto y calibre normal. Nódulos pulmonares (5), presentes en estudio previo, el de mayor tamaño mide 6 mm. ubicado en el segmento superior del lóbulo inferior derecho. No se observan nuevos nódulos. No se identifica derrame pleural ni neumotórax. Corazón de tamaño normal. No se identifican linfonodos mediastínicos ni hiliares mayores de 10 mm.
IMPRESIÓN: Nódulos pulmonares bilaterales de naturaleza indeterminada sin cambios al comparar con estudio anterior.